TC de tórax

Descripción de hallazgos:
Árbol traqueo-bronquial principal permeable. Pulmones poco insuflados y artefactos de movimiento. No se observa focos de condensación ni nódulos sospechosos. No se observa derrame pleural. Superficies pleurales y pericárdica sin alteraciones. Corazón de tamaño normal. Dilatación de aorta ascendente, mide 41 mm. Ateromatosis aórtica calcificada. Arteria pulmonar de calibre normal. No se observan adenopatías mediastínicas. Cambios degenerativos dorsales. No se observan lesiones óseas destructivas en el esqueleto torácico. Lesión fusiforme de estirpe lipomatosa en el músculo infraespinoso izquierdo de 18 mm en el eje axial, de contorno bien delimitado y homogénea, de aspecto no agresivo.

Impresión:
Sin evidencia de diseminación torácica Ateromatosis aórtica calcificada. Lesión de estirpe lipomatosa en el hombro izquierdo.